Informe de TC de tórax

Hallazgos:
Vía aérea principal permeable. Persisten sin cambios significativos las lesiones nodulares alveolares periféricas de los lóbulos superiores con pequeñas cavitaciones, rodeadas de vidrio esmerilado. Ha aparecido un foco de condensación periférico en el segmento apicoposterior de lóbulo superior izquierdo, otro periférico heterogéneo hipodenso en el segmento basal posterior del lóbulo inferior derecho y pequeñas opacidades nodulares periféricas adosadas a vasos en el segmento anterior del lóbulo superior derecho. Ha disminuido de tamaño el foco de relleno alveolar de la língula con centro hipodenso. Bandas atelectásicas bibasales. No se observa derrame pleural. Grandes vasos mediastínico permeables. Dilatación de la arteria pulmonar, ya descrita previamente. No se observa trombos en sus ramas principales. Corazón de tamaño conservado. Leve derrame pericárdico. Linfonodos mediastínicos e hiliares menores de 10 mm, sin cambios. Catéter central derecho con extremo distal en vena cava superior. No se observa lesiones óseas destructivas.

Impresión:
Aumento de los focos de condensación y nódulos periféricos pulmonares bilaterales, concordante con embolias sépticas. Signos de hipertensión pulmonar. Leve derrame pericárdico.